INFORME DE TC DE TÓRAX
DESCRIPCIÓN DE HALLAZGOS: Árbol traqueo-bronquial principal permeable. Pulmones adecuadamente insuflados, sin imágenes de vidrio esmerilado, condensación ni nódulos sospechosos. Bandas atelectásicas basales izquierdas y en língula. Superficies pleurales y pericardio sin alteraciones. Corazón de tamaño normal. Calcificación del plano valvular aórtico. Grandes vasos mediastínicos de trayecto y calibre normales. Ateromatosis cálcica aórtica y de vasos supraaórticos. No se observan linfonodos mediastínicos ni axilares aumentados de tamaño. Esqueleto torácico sin lesiones infiltrativas ni traumáticas. Hernia hiatal por deslizamiento con ascenso de todo el fondo gástrico, con abundante contenido alimentario en su interior y en el esófago distal. Cambios postquirúrgicos gástricos. Tenue contenido denso en bacinete de la vesícula biliar.
IMPRESIÓN: Hernia hiatal con asenso de todo el fondo gástrico al tórax, con abundante contenido alimentario en su interior y en el esófago distal. Ateromatosis aortocoronaria y de vasos supraaórticos. Contenido denso en el bacinete vesicular, que pudiera corresponder a barro o litiasis. Se sugiere complementar con ecotomografía abdominal.